Tomografía computada de tórax

Descripción de hallazgos:
Árbol traqueo-bronquial principal permeable. Pulmones adecuadamente insuflados. No se identifican imágenes de condensación ni nódulos. Superficies pleurales y pericardio sin alteraciones. Corazón de tamaño normal. Grandes vasos mediastínicos de trayecto y calibre normales. No se observa linfonodos mediastínicos aumentados de tamaño. Esqueleto torácico sin lesiones. Espondilosis dorsal multisegmentaria. Región mamaria izquierda con elementos de densidad metálica. En la porción lateral de los músculos pectoral mayor y menor izquierdos y región axilar se observa un tejido con densidad de partes blandas de márgenes irregulares, de aproximadamente de 26 x 46 mm en sus diámetros transversos y anteroposterior respectivamente, que puede ser residual postquirúrgico. Adyacente a éste, en la axila, se observa varios linfonodos de morfología redondeada agrupados, de hasta 11 mm.

Impresión diagnóstica:
Pequeñas adenopatías axilares izquierdas, inespecíficas.